TOMOGRAFÍA COMPUTADA DE TÓRAX

HALLAZGOS:
Tráquea y bronquios permeables. Engrosamiento difuso de paredes bronquiales en ambos pulmones, mayor en las regiones inferiores asociado a algunas imágenes de impactación mucosa de la vía aérea proximal. No se observa dilatación bronquial. No se observan focos de condensación. Superficies pleurales normales. Grandes vasos de configuración y calibre conservado. Corazón de tamaño normal. Linfonodo mediastínico paratraqueal izquierdo e hiliares levemente aumentados de tamaño. Linfonodo paracardíaco aumentado de tamaño de 1,8 cm de diámetro mayor. En el abdomen se observan signos de daño hepático crónico e hipertensión portal. Cálculos vesiculares.

IMPRESIÓN:
Examen sin evidencias de neumonia. Hallazgos compatibles con enfermedad inflamatoria de la vía aérea. Linfonodos mediastínicos e hiliares levemente aumentados de tamaño, posiblemente reactivos. Signos de daño hepático crónico e hipertensión portal. Colelitiasis. /addendum 9/22/2010 Addendum escrito por: Addendum: En mediastino anterior se identifica un nódulo de 1 cm de diámetro que puede corresponder a adenopatía o lesión tímica.